Informe de TC de tórax
Descripción de hallazgos: Tráquea y bronquios principales permeables. Lesión masiforme que realza en forma heterogénea y periférica, ocupando la totalidad del lóbulo superior derecho y que determina una amputación de los bronquios segmentarios a este nivel. Se asocia a múltiples lesiones masiformes y nódulos pulmonares bilaterales de distinto tamaño y de distribución aleatoria en todos los lóbulos. No se identifican focos de condensación. Atelectasias subsegmentarias bibasales. Leve enfisema pulmonar. Leve derrame pleural bilateral hacia los segmentos dependientes. No se identifica neumotórax ni derrame pericárdico. Corazón de tamaño normal. Grandes vasos mediastínicos de calibre normal, con placas de ateromas calcificadas en el arco aórtico, en el origen de los vasos supraaórticos y en las arterias coronarias. Arteria subclavia derecha aberrante, como variante anatómica. Linfonodos mediastínicos aumentados de tamaño, de hasta 11 mm en el grupo paratraqueal derecho. Lesiones escleróticas que comprometen arcos costales izquierdos en su aspecto antero-lateral del 2° al 5° arco costal. No se identifican otras lesiones traumáticas ni infiltrativas. Quiste hepático en el segmento IV, visible en angiotc de abdomen del 2015.
Impresión: Leve derrame pleural bilateral. Enfisema pulmonar leve. Lesiones escleróticas en los arcos costales izquierdos, inespecíficas. Ateromatosis aortocoronaria.